Informe de TC de tórax
Hallazgos: Árbol traqueo-bronquial principal permeable. No se observan focos de condensación. Pequeño nódulo alargado de 3 mm en el segmento basal posterior del lóbulo inferior izquierdo (imagen 384). Leve enfisema parasepatal y centroacinar de predominio superior. Superficies pleurales y pericardio sin alteraciones. Corazón de tamaño normal. Grandes vasos mediastínicos de trayecto y calibre normales. No se observan linfonodos mediastínicos aumentados de tamaño. Esqueleto torácico sin lesiones traumáticas ni infiltrativas evidentes.
Impresión: Pequeño nódulo pulmonar basal izquierdo de naturaleza indeterminada, podría corresponder a impactación mucosa bronquiolar, se sugiere controlar. Leve enfisema paraseptal y centroacinar.